Descripción de hallazgos:
Vía aérea principal permeable. Engrosamiento difuso de las paredes bronquiales. Leve enfisema pulmonar paraseptal. No se observa focos de condensación ni nódulos pulmonares sospechosos. Posible pequeña malformación vascular periférica en el segmento basal lateral del LII. Tenues opacidades en vidrio esmerilado periféricas en el lóbulo inferior derecho. Glándula tiroides aumentada de tamaño. Grandes vasos mediastínicos permeables. Placas de ateroma calcificadas y no calcificadas parietales aórticas. Destaca engrosamiento parietal circunferencial del origen de los troncos supraaórticos, en un segmento corto, que determina estenosis de aproximadamente 50% de calibre de los vasos, no se observa alteración del tejido adiposo circundante. Corazón de tamaño aumentado, con leve dilatación de las cámaras derechas. Calcificaciones en arterias coronarias. No se observa derrame pericárdico. Pequeña hernia hiatal por deslizamiento. No se observaron adenopatías ni lesiones óseas.

Impresión diagnóstica:
Sin evidencia de diseminación torácica. Ateromatosis aortocoronaria. Engrosamiento parietal circunferencial proximal de los troncos supraaórticos, pudiera ser de origen inflamatorio (vasculitis de grandes vasos) o ateromatoso. Dilatación de cámaras cardíacas derechas. Bocio difuso. Enfisema pulmonar.